TC de tórax
Hallazgos: Árbol traqueobronquial principal permeable. No se identifican focos de condensación ni nódulos pulmonares. No se observa derrame pleural ni neumotórax. Corazón de tamaño normal. No se observa derrame pericárdico. Grandes vasos mediastínicos de calibre normal. El tronco de la arteria pulmonar mide 23 mm. No se observa adenopatías mediastínicas ni lesiones óseas de aspecto agresivo. Foco de enostosis en el tercio proximal de la clavícula izquierda.
Impresión diagnóstica: Examen sin hallazgos sugerentes de diseminación torácica.